Informe de TC de tórax
Descripción de hallazgos: Vía aérea principal permeable. Escasas secreciones en bronquio fuente derecho. No se identifica focos de condensación, derrame pleural ni neumotórax. Pequeña opacidad en vidrio esmerilado peribronquiolar en el lóbulo medio, que no ha variado desde 2014. No han aparecido otros nódulos. Corazón de tamaño normal. No se identifica derrame pericárdico. Grandes vasos mediastínicos de calibre y trayecto normales. No se observa linfonodos mediastínicos o hiliares pulmonares aumentados de tamaño. Esqueleto torácico sin lesiones destructivas ni infiltrativas evidentes. Se ha definido un nódulo con captación del medio contraste en el lecho tiroideo a derecha de aproximadamente 14 x 8 mm.
Impresión: Nódulo sólido del lecho tiroideo derecho, que puede corresponder a remanente tiroideo.